Hallazgos:
Tráquea y bronquios principales permeables. No se observan imágenes de condensación pulmonar. Hacia la periferia y ambas bases pulmonares se observa persistencia del patrón reticular intralobulillar el cual ha aumentado, asociado a la presencia de bronquiectasias por tracción las cuales han aumentado respecto del estudio previo. No se observa panalización. Quiste pulmonar de 11 mm en el segmento anterior del lóbulo superior izquierdo, sin cambios respecto a estudio previo. No se observa derrame pleural ni neumotórax. Grandes vasos mediastínicos de calibre y trayecto conservado. El tronco de la arteria pulmonar mide 27 mm, la aorta ascendente mide 33 mm y la aorta descendente 25 mm de diámetro mayor respectivamente. Ateromatosis cálcica del cayado aórtico y aorta descendente. Corazón de tamaño normal. No se observa derrame pericárdico. Ateromatosis coronaria. Persisten linfonodos paratraqueales derechos, izquierdos y subcarinales aumentados de tamaño, hasta 12 mm, sin cambios respecto a estudio previo. Fractura de los arcos costales posteriores de la 5 ° a la 8 ° costilla, no consolidadas, a izquierda. Fracturas de los arcos costales posteriores 6° y 7° a derecha. Fracturas de las apófisis transversas de T4, T5 y T6 a izquierda, no consolidadas.

Impresión diagnóstica:
Enfermedad pulmonar difusa intersticial, con progresión de la fibrosis. Linfonodos mediastínicos aumentados de tamaño, según lo descrito, sin cambios respecto a estudio previo. Ateromatosis cálcica aórtica. Ateromatosis coronaria. Fracturas costales bilaterales, según lo descrito y fractura de las apófisis transversas de T4, T5 y T6 a izquierda, no consolidadas.